Tomografía computada de tórax
Hallazgos: Pulmones hipoinsuflados y con artefactos de movimiento, lo que limita parcialmente el estudio. Árbol traqueo-bronquial principal permeable, con engrosamiento parietal bronquial difuso. Dilataciones bronquiales cilíndricas y varicosas bilaterales de predominio superior. Disminución de volumen del lóbulo superior derecho, asociado a bandas fibrocicatriciales y material de sutura en segmento apical y posterior de lóbulo superior derecho y anterior del lóbulo inferior derecho. Opacidades parcheadas en vidrio esmerilado asociadas a pequeños focos de condensación en el lóbulo superior derecho. Foco de condensación adyacente la cisura menor derecha. Nódulo pulmonar sólido de 8 mm en el segmento superior de la língula (imagen 142). A retículo división del lado posterior en lóbulos inferiores, de tipo ventilatorio. Adherencia pleural basal anterior del lóbulo inferior derecho, adyacente material de sutura. No se observa derrame pleural. Corazón aumentado de tamaño globalmente, sin derrame pericárdico. Calcificaciones parietales coronarias y del plano valvular aórtico. Calcificaciones parietales aórticas y en arteria subclavia izquierda. Dilatación del tronco de la arteria pulmonar, mide 36 mm. Dilatación de la aorta descendente hasta 34 mm. Marcapasos en región prepectoral izquierda con extremos distales de electrodos en aurícula y ventrículo derechos y seno coronario. Adenopatías paratraqueales inferiores derechas e hiliares derechas de hasta 12 mm. Nódulo tiroideo exofítico de 12 mm en el polo inferior del lóbulo tiroideo derecho. Esqueleto torácico sin lesiones infiltrativas ni traumáticas. En las porciones visibles del abdomen se identifica edema perirrenal bilateral mayor a derecha, asociado con lesión hipodensa de 24 mm en su polo superior del riñón derecho. Adenopatías en ligamento gastrohepático hasta 13 mm, mesentéricas de hasta 12 mm y retroperitoneales de hasta 11 mm. leve dilatación de la vía biliar extrahepática de hasta 10 mm. Divertículos de colon sin signos de complicación.
Impresión diagnóstica: Opacidades en vidrio esmerilado asociadas a pequeños focos condensantes de predominio lóbulo superior derecho, de aspecto inflamatorio - infeccioso. Adenopatías mediastínicas e hiliares derechas. Cambios postquirúrgicos y fibrocicatriciales en pulmón derecho. Bronquiectasias bilaterales. Nódulo pulmonar izquierdo que se sugiere controlar en seis meses. Cardiomegalia global. Degeneración cálcica valvular aórtica. Dilatación del tronco de la arteria pulmonar y de la aorta descendente. Ateromatosis aortocoronaria y supraaórtica. Nódulo tiroideo derecho. Cambios edematosos perirrenales y mesentéricos asociados a adenopatías gastrohepáticas, mesentéricas y retroperitoneales que se sugiere estudiar dirigidamente. Lesión hipodensa en el polo superior del riñón derecho, indeterminada. Leve dilatación de la vía biliar extrahepática. Divertículos de colon.